TC DE TÓRAX
HALLAZGOS: Aorta torácica de calibre y trayecto conservados en todos sus segmentos. No se observa placas ateromatosas calcificadas en la raíz aórtica ni en la aorta ascendente. Medidas de la aorta: anillo valvular mide 21 x 25 mm, región sinusal 33 mm, unión sinotubular 25 mm, aorta ascendente proximal 28 mm, istmo 22 mm, aorta descendente 20 mm. Origen de coronaria izquierda a 18 mm y origen de coronaria derecha a 17 mm del anillo valvular aórtico. Arterias subclavias de calibre y trayecto normales. Origen común de la arteria carótida derecha con el tronco braquiocefálico derecho. Tronco de la arteria pulmonar de 20 mm de diámetro. Corazón de tamaño normal. Extensas calcificaciones en vasos coronarios. Imagen lineal hipodensa subendocardica que compromete las paredes inferior y lateral del VI en el tercio basal, de aspecto secuelar isquémico. Aumento de grosor de las paredes del VI hasta 13 mm. No se observa derrame pericárdico. La distancia mínima entre el borde posterior del esternón y el ventrículo derecho es de 8 mm. Linfonodos mediastínicos de tamaño normal. Superficie pleural sin alteraciones. Árbol traqueo-bronquial principal permeable. Pulmones sin imágenes de condensación ni nódulos mayores de 5 mm. Esqueleto torácico sin de aspecto agresivo.
IMPRESIÓN: Ateromatosis coronaria. Hipertrofia y cambios de aspecto secuelar isquémico del VI.